TC de tórax

Descripción de hallazgos:
Tráquea y bronquios principales permeables. Persisten de similares características los pequeños focos de condensación en el segmento posterior del lóbulo superior derecho, con algunas imágenes centrolobulillares en "árbol en brote" satélites No han aparecido otros focos de condensación ni nódulos sospechosos. Han aumentado de tamaño algunos linfonodos hiliares derechos , subcarinales y uno medial al bronquio intermedio, parcialmente calcificado. En algunos de ellos se ha hecho evidente un centro hipodenso. Discreto aumento de tamaño de linfonodos aortopulmonares. Los restantes linfonodos mediastínicos no presentan cambios significativos. Bandas atelectásicas en ambos lóbulos inferiores. No se observa derrame pleural ni neumotórax. Corazón de tamaño conservado, sin derrame pericárdico. Grandes vasos mediastínicos permeables y de calibre conservado. Se mantienen las adenopatías axilares bilaterales, de hasta 15 mm. No se identifican lesiones óseas de aspecto agresivo. Hepatoesplenomegalia.

Impresión diagnóstica:
Pequeño foco en el lóbulo superior derecho, sin variación respecto estudio previo. Adenopatías mediastínicas, hiliares y/o axilares bilaterales, algunos con centro hipodenso. Considerar la posibilidad de TBC.